TC de tórax

Descripción de hallazgos:
Árbol traqueo-bronquial principal permeable. Engrosamiento leve de las paredes bronquiales y algunas bronquiectasias cilíndricas en el lóbulo medio con impactación mucosa y banda atelectásica adyacente. En cortes espiratorios se observa patrón de atenuación en mosaico. Pulmones hiperinsuflados. No se observa focos de condensación ni nódulos sospechosos. Opacidades líneales en el lóbulo medio y en la língula de aspecto atelectásico. Superficies pleurales y pericardio sin alteraciones. Corazón de tamaño normal. Ateromatosis cálcica de arterias coronarias. Grandes vasos mediastínicos de trayecto y calibre normales. Ateromatosis cálcica de la raíz aórtica, arco aórtico y aorta descendente. No se observa linfonodos mediastínicos aumentados de tamaño. Esqueleto torácico sin lesiones traumáticas ni destructivas. Hipercifosis dorsal. Pequeña en forma de posterior derecha con contenido adiposo. Pequeño nódulo perihepático de 11 mm

Impresión:
Signos inflamatorios de la vía aérea y signos sugerentes de obstrucción de la vía aérea distal. Escasas bronquiectasias aisladas en el lóbulo medio. Ateromatosis aorto-coronaria.